Tomografía computada de tórax

Descripción de hallazgos:
Examen técnicamente adecuado, con buena opacificación de la arteria pulmonar y sus ramas. No se observan defectos de llene en el árbol arterial pulmonar compatibles con trombos. Tronco de la arteria pulmonar de 25 mm de diámetro. Cámaras cardiacas de tamaño conservado, con relación VD/VI < 1. Calcificación en el plano valvular aórtico. Grandes vasos mediastínicos sin alteraciones. Ateromatosis cálcica aortica y de vasos supraaórticos. Adenopatías subcarinales de hasta 10 mm. Leve derrame pericardico. Leve derrame pleural bilateral, mayor a derecha. Árbol traqueo-bronquial principal permeable. Engrosamiento bronquial bilateral. Tráquea con morfología en vaina de sable, hallazgo que se observa en casos de EPOC. Opacidades en vidrio esmerilado y focos de condensación parchados peribroncovasculares en el lóbulo medio, y ambos lóbulos inferiores, donde se identifican bandas atelectasicas asociadas. Engrosamiento de las cisuras. No se observan nódulos pulmonares mayores a 5 mm. Esqueleto torácico sin lesiones traumáticas ni infiltrativas evidentes.

Impresión:
Examen sin evidencias de tromboembolismo pulmonar. Leve derrame pleural bilateral, mayor a derecha. El engrosamiento bronquial y de las cisura puede estar en contexto de edema intersticial. Pequeños focos de relleno alveolar y opacidades en vidrio esmerilado en los segmentos descritos ¿Edema? ¿Inflamatorio?. Ateromatosis cálcica aortica y de vasos supraaórticos.